INFORME DE TC DE TÓRAX
DESCRIPCIÓN DE HALLAZGOS: Tráquea y bronquios principales permeables. Tráquea desplazada hacia la derecha y estenosada por masa en mediastino superior dependiente del lóbulo tiroideo izquierdo, que mide 46 x 48 x 67 mm en sus diámetros antero-posterior, transverso y longitudinal respectivamente. Esta masa es heterogénea, presenta calcificaciones gruesas de hasta 9 mm y áreas que no realzan con el medio de contraste y se extiende al mediastino hasta el nivel del arco aórtico. El diámetro transverso mínimo de la tráquea se encuentra en su tercio medio, es de 4 mm. Los tejidos circundantes y grandes vasos adyacentes hasta masa mediastínica sin alteraciones significativas. Sin condensaciones pulmonares. Tres nódulos pulmonares derechos menores a 5 mm (imagen 88, 96 y 178). Pleura y pericardio sin alteraciones. Corazón de tamaño normal. Grandes vasos mediastínicos de calibre y trayecto normales. Nódulo heterogéneo con calcificación gruesa paratraqueal inferior izquierdo de 16 mm en su eje menor. Resto de linfonodos mediastínicos, hiliares y axilares menores a 10 mm de diámetro menor. Sin lesiones óseas destructivas. Lesiones focales hepáticas hipodensas de hasta 12 mm en segmento II y en el bazo de hasta 12 mm. Nódulos gastrohepáticos anteriores de hasta 8 mm.
IMPRESIÓN: Masa tiroidea izquierda con extensión mediastínica, con las características descritas. Nódulo mediastínico paratraqueal inferior izquierdo, que puede corresponder a adenopatía o a extensión del bocio. Pequeños nódulos pulmonares (3) de naturaleza indeterminada. Imágenes hipodensas en hígado y bazo y nódulos gastrohepáticos, inespecíficos.